Descripción de hallazgos:
Árbol traqueo-bronquial principal permeable. No se observan imágenes de condensación. Opacidad nodular de 5 mm en vidrio esmerilado en el segmento ápico-posterior del lóbulo superior izquierdo (imagen 53), sin variación de tamaño con estudio previo. La opacidad periférica en vidrio esmerilado del lóbulo medio prácticamente ha desaparecido. No se observa otros nódulos pulmonares. Superficies pleurales y pericardio sin alteraciones. Corazón de tamaño normal. Grandes vasos mediastínicos de trayecto y calibre conservado. Ateromatosis cálcica aortica y coronaria. No se identifica linfonodos mediastínicos aumentados de tamaño. Esqueleto torácico sin lesiones traumáticas ni infiltrativas. Pequeñas hernias diafragmáticas posteriores bilaterales con contenido adiposo. Imagenes focales hepáticas hipodensas de aspecto quístico, la mayor en el lóbulo izquierdo de 33 mm, sin variación.

Impresión diagnóstica:
Control de pequeño nódulo en vidrio esmerilado en LSI, estable. Ateromatosis cálcica aortocoronaria.